Tomografía computada de tórax
Hallazgos: Árbol tráqueo-bronquial principal permeable. Cambios cicatriciales pleuropulmonares apicales, sin variaciones. Bronquiectasias en el segmento apicoposterior del LSD y bronquiectasias quísticas en el LII, predominantemente en el segmento superior asociadas a retracción del parénquima adyacente, sin cambios significativos. Atelectasia cicatricial subsegmentaria de la língula. Leve enfisema paraseptal y centro-lobulillar, sin cambios. No se identifican focos de condensación. Nódulo pulmonar sólido derecho de 5 mm (imagen 265), sin cambios respecto de examen previo. No han aparecido nuevos nódulos. Superficie pleural sin variaciones. Desviación del mediastino a izquierda. Corazón de tamaño normal. Pericardio sin alteraciones. Grandes vasos mediastínicos de trayecto y calibre normales. No se observa linfonodos mediastínicos aumentados de tamaño. El resto del estudio no muestra cambios significativos. Quiste renal izquierdo.
Impresión: Bronquiectasias bilaterales, de predominio en el lóbulo pulmonar izquierdo, sin cambios. Enfisema pulmonar. Nódulo pulmonar basal derecho, de naturaleza inespecífica, sin cambios. Quiste renal izquierdo